Hallazgos: Árbol tráqueo-bronquial principal permeables. Se observa Atelectasia completa del lóbulo medio sin evidencias de obstrucción bronquial. Disminución de volumen en la língula. Áreas pequeñas de condensación de bordes difusos y otros nodulares en segmento apical y posterior LSD, en segmento apicoposterior y lingular de LSI, asociado a múltiples nódulos centrolobulillares en árbol en brote, distribuidos principalmente en lóbulos superiores y segmentos superiores de lóbulos inferiores. Además de bronquiectasias cilíndricas principalmente en segmento medio y lingular, algunas con impactación mucosa en su interior. No se observa derrame pleural. Grandes vasos mediastínicos de trayecto y calibre normal. Tronco de arteria pulmonar mide 27 mm. Placas ateromatosas cálcicas aorticas y de arterias coronarias. Corazón de tamaño normal. Linfonodos hiliares levemente aumentados de tamaño. Pequeños nódulos tiroídeos izquierdos.
Impresión: Bronquiectasias y signos de bronquiolitis infecciosa difusa. Atelectasia de aspecto cicatricial del lóbulo medio y atelectasia parcial de la língula. En el diagnóstico etiológico se sugiere considerar micobacteria atípica (MAC). Aterosclerosis aórtica y coronaria.